Descripción de hallazgos:
Árbol tráqueo-bronquial principal permeable. Grandes vasos mediastínicos de trayecto y calibre normal. Catéter de quimioterapia con extremo distal en vena cava superior. Bandas atelectasicas bibasales. Condensación basal izquierda. Mínimo derrame izquierdo. No se observa linfonodos mediastínicos aumentados de tamaño. Corazón de tamaño normal. Leve derrame pericardico. Con respecto a estudio previo, actualmente ha disminuido de tamaño masa supraclavicular izquierda, manifestada por asimetría de los músculos escalenos. Falta de congruencia y abundante proliferación osea de unión esternoclavicular izquierda

Impresión diagnóstica:
Condensación basal izquierda Mínimo derrame pleural y pericardico a izquierda